TC DE TÓRAX
HALLAZGOS: Árbol tráqueo bronquial principal permeable. Pequeñas bronquiectasias del lóbulo inferior izquierdo sin cambios. Pulmones adecuadamente insuflados, sin imágenes de condensación. Persisten los pequeños nódulos pulmonares bilaterales sólidos y en vidrio esmerilado, sin cambios. Enfisema paraseptal y centrolobulillar bilateral de predominio basal izquierdo, sin cambios significativos. Banda de aspecto fibrótica residual con enfisema perilesional en el segmento posterior del lóbulo superior derecho. No se observa derrame pleural ni pericárdico. Grandes vasos mediastínicos de calibre y trayectos conservados. La arteria pulmonar mide 26 mm. Algunas placas de ateroma calcificadas aorto-coronarias y de ramas supraaórticas. Reservorio de quimioterpia en hemitórax superior izquierdo con catéter en VCS. Corazón de tamaño normal. No se observan linfonodos mediastínicos aumentados de tamaño. Cambios postquirúrgicos de esófago distal con gastro-entero anastomosis.
IMPRESIÓN: Nódulos pulmonares bilaterales indeterminados, estables. Enfisema pulmonar leve. Ateromatosis aórto-coronaria.